Tomografía computada de tórax

Hallazgos:
Se cuenta con tomografía de tórax previa del 31 de Marzo del 2008. Nódulo mediastínico paraesofágico derecho superior de 1,6 cm de diámetro con algunas calcificaciones en su espesor, no presente en examen previo. Adenopatía paracardiaca derecha de 15 mm de diámetro no visible en examen previo. Han aparecido numerosos engrosamientos pleurales nodulares de hasta 2 cm de espesor. Han aumentado de tamaño los engrosamientos pleurales pre existentes en la superficie diafragmatica derecha. En el lóbulo medio han aparecido al menos dos nódulos periféricos no presentes en TAC previo de aproximadamente 5 mm de diámetro. En el extremo inferior del segmento medial del lóbulo medio se observa otro nódulo de 2 cm de diámetro que aparentemente infiltra el tejido adiposo epipericárdico. Cámaras cardiacas de tamaño normal. Grandes vasos mediastínicos sin alteraciones.

Impresión:
Numerosas lesiones nodulares pleurales compatibles con metástasis, no visibles en tomografía previa. Aparición de nódulos pulmonares en el lóbulo medio.